Hallazgos: Árbol traqueo-bronquial principal permeable. Múltiples nódulos subpleurales derechos, la mayoría completamente calcificados, de hasta 9 mm de diámetro, que se asocian a extensas placas pleurales calcificadas. Nódulo de 8 mm subpleural en el segmento lateral del lóbulo medio, de 7 mm en el segmento basal posterior del LID y tres de 3 mm en el segmento basal posterior del LII. No se observa derrame pleural. Corazón de tamaño normal. Ateromatosis cálcica de arterias coronarias. Grandes vasos mediastínicos sin alteraciones. Linfonodos mediastínicos de tamaño normal. Esqueleto torácico sin alteraciones significativas.
Impresión: Placas y nódulos pleurales cálcicos a derecha de aspecto secuelar. Nódulos pulmonares bilaterales no calcificados de naturaleza indeterminada. Ateromatosis cálcica de arterias coronarias.